Informe de TC de tórax

Hallazgos:
Examen técnicamente adecuado, con buena opacificación de la arteria pulmonar y sus ramas. Defectos de llene en el segmento anterior del lóbulo superior derecho y en el segmento basal lateral del lóbulo inferior izquierdo, compatibles con trombos. No se observan otros defectos de llene en los restantes segmentos del árbol arterial pulmonar. Tronco de la arteria pulmonar de 22 mm de diámetro. Cámaras cardiacas de tamaño conservado, con relación VD/VI < 1. Grandes vasos mediastínicos sin alteraciones. No se observan adenopatías mediastínicas, hiliares ni axilares. Superficies pleurales y pericardio sin alteraciones. Árbol traqueo-bronquial principal permeable. Atelectasias subsegmentarias periféricas en la región posterior de ambos lóbulos inferiores, hipoventilatorias. No se observan focos de condensación ni nódulos pulmonares sospechosos. Esqueleto óseo sin lesiones de aspecto agresivo.

Impresión:
Examen compatible con tromboembolismo pulmonar bilateral, sin sobrecarga ventricular.